Tomografía computada de tórax
Hallazgos: Árbol tráqueo-bronquial con tubo endotraqueal a 70 mm de la carina. Cumulo de secreciones en traquea distal. Catéter venoso yugular derecho con extremo distal en aurícula derecha. Sonda enteral con extremo distal en abdomen. Derrame pleural bilateral. Asociado a condensación pasiva de lóbulos inferiores. Corazón de tamaño normal. Arteria y venas pulmonares de trayecto y calibre normales. Origen común de tronco braquiocefálico derecho con arteria carótida izquierda. No se observan linfonodos mediastínicos aumentados de tamaño. Esqueleto torácico sin lesiones traumáticas ni osteolíticas evidentes.
Impresión: Derrame pleural bilateral, asociado a atelectasia pasiva de lóbulos inferiores.